Descripción de hallazgos:
Adecuado contraste de la arteria pulmonar y sus ramas, no se identifica defectos de llenado sugerentes de trombos. Tronco arterial pulmonar mide 30 mm. Extensso tumor sólido del mediastino prevascular, de densidad homogénea, no presenta calcificaciones ni áreas hipodensas, se extiende aproximadamente desde el nivel de la arteria pulmonar hacia cefálico, contactando el pericardio, la aorta ascendente y la arteria pulmonar, con un fino plano de clivaje adiposo con estas estructuras, hacia cefálico alcanza el nivel de los vasos del cuello bajo la tiroides, engloba los troncos supraaórticos, contacta la tabla interna del esternón sin determinar osteolisis. Se asocia a menor calibre de la vena cava superior y no hay representación de las venas yugular interna izquierda ni braquiocefálica izquierda, con abundante desarrollo de circulación colateral venosa en el mediastino y la pared torácica. Aorta torácica permeable y de calibre normal. Como variante anatómica, la arteria vertebral nace en el arco aórtico. Corazón de tamaño normal, no se observa derrame pericárdico. Tampoco se observaron adenopatías mediastínicas. Adenopatías cervicales inferiores bilaterales de hasta 15 mm y prevasculares izquierdas de hasta 9 mm. No se observa derrame pleural. Vía aérea principal permeable. No se observa focos de condensación ni nódulos pulmonares. Sin lesiones óseas de carácter agresivo. Disminución difusa de la densidad hepática compatible con esteatosis.

Impresión:
Sin evidencia de tromboembolismo pulmonar. Masa mediastínica anterior de aspecto neoplásico, según lo descrito. Adenopatías cervicales inferiores.